Descripción de hallazgos: Venas subclavias e innominada permeables y de calibre normal. Disminución de calibre de la porción visible de la vena yugular interna izquierda, peremeable. Porción valorable de la vena yugular interna derecha permeable y de calibre normal. Vena cava superior permeable y de calibre normal, sin embargo, presenta una imagen lineal fina hipodensa que se extiende desde la vena braquiocefálica derecha a su porción distal y otra imagen similar a nivel de la desembocadura en la aurícula derecha, compatibles con fragmentos de trombos. No se identifica colaterales venosas. Catéter de hemodiálisis yugular izquierdo, con extremo distal en vena axilar del mismo lado. Aorta torácica de calibre y trayecto conservados en todos sus segmentos, no se identifican zonas de estenosis, aneurismas, hematomas ni flap de disección. Troncos supraaórticos permeables. Tronco de la arteria pulmonar de calibre normal, permeable, así como sus ramas principales. Corazón de tamaño normal. Mínima cantidad de líquido pericárdico. No se observaron adenopatías. No se observa derrame pleural. Árbol traqueo-bronquial principal permeable.. No se observa imágenes de condensación, vidrio esmerilado ni nódulos pulmonares de carácter sospechoso. Esclerosis y rasgo de fractura no desplazada en la cabeza humeral derecha.
Impresión diagnóstica: Secuelas de trombosis de venas yugular interna izquierda, braquiocefálica derecha y de vena cava superior, según lo descrito. Fractura no desplazada de la cabeza humeral derecha.